Informe de TC de tórax

Hallazgos:
Aorta de calibre y trayecto conservados en todos sus segmentos torácicos. Alcanza un calibre máximo 27 mm en aorta ascendente. No se identifican flaps de disección ni estenosis. Carótida izquierda con origen del tronco braquiocefálico. Restantes vasos supraaórticos permeables. Placa ateromatosa calcificada en origen de la arteria subclavia izquierda. No se observan defectos de llene en el árbol arterial pulmonar compatibles con trombos. Corazón de tamaño normal. Tronco de la arteria pulmonar de 25 mm de diámetro. No se observan linfonodos mediastínicos aumentados de tamaño. No se aprecia derrame pleural ni pericárdico. Pequeñas hernias de Bochdalek bilaterales, con ascenso de tejido adiposo. Árbol traquebronquial principal permeable. Parénquima pulmonar, sin imágenes de condensación ni nódulos sospechosos. Esqueleto torácico sin lesiones infiltrativas ni destructivas evidentes. Cambios degenerativos de la columna dorsal. Pequeña hernia hiatal por deslizamiento. Calcificación en el plano glandular de la mama derecha.

Impresión:
Leve ateromatosis aórtica y de vasos supraaórticos. Pequeñas hernias de Bochdalek. Hernia hiatal.